TC de tórax
Hallazgos: Árbol traqueo-bronquial principal permeable, con engrosamiento de las paredes bronquiales. Pulmones hipoinsuflados. Focos de relleno alveolar bilaterales de predominio en el lóbulo superior izquierdo y lóbulo inferior derecho, asociado a áreas de vidrio esmerilado Atelectasia parcial del lóbulo inferior derecho. Derrame pleural bilateral mayor a derecha. Corazón de tamaño aumentado. Pericardio sin alteraciones. Grandes vasos mediastínicos de trayecto y calibre normales. Ateromatosis aórtica No se observan linfonodos mediastínicos aumentados de tamaño. Bocio Esqueleto torácico sin lesiones traumáticas evidentes.
Impresión: Focos de relleno alveolar bilateral de aspecto inflamatorio - infeccioso. Derrame pleural bilateral, mayor a derecha. Atelectasia parcial del lóbulo inferior derecho. Cardiomegalia. Ateromatosis aórtica. Bocio.